INFORME DE TC DE TÓRAX
HALLAZGOS: Árbol traqueo-bronquial principal permeable, con engrosamiento parietal bronquial del lóbulo medio, asociado a algunos tapones mucosos. Foco de condensación del segmento medial del lóbulo medio, asociado a opacidades centrolobulillares, algunas con morfología en árbol en brote. Estabilidad de los nódulos sólidos pulmonares, uno de 2 mm en segmento superior de la língula (imagen 139) y otro de 4 mm en el segmento basal lateral del lóbulo inferior izquierdo (imagen 211). Pequeños nódulos calcificados bilaterales, benignos. Superficies pleurales y pericardio sin alteraciones. Corazón de tamaño normal. Grandes vasos mediastínicos de trayecto y calibre normales. No se observan linfonodos mediastínicos ni axilares aumentados de tamaño. Esqueleto torácico sin lesiones infiltrativas ni traumáticas. Cambios quirúrgicos de la esófago-entero anastomosis. Reservorio de quimioterapia en región pectoral derecha con extremo de catéter en vena cava superior.
IMPRESIÓN: Foco de condensación y signos de bronquiolitis infecciosa del lóbulo medio. Estabilidad en el tamaño de los pequeños nódulos pulmonares conocidos.